Informe de TC de tórax

Hallazgos:
Árbol traqueo-bronquial principal permeable. Pulmones adecuadamente insuflados, sin imágenes de condensación y nódulos. Se observan opacidades lineales interlobulillares en ambas bases pulmonares, asociadas a escasas bronquioloectasias, de carácter inespecífico. Atelectasias subsegmentarias basales bilaterales, de tipo posicional. Superficies pleurales y pericardio sin alteraciones. Corazón de tamaño normal. Grandes vasos mediastínicos de calibre y trayecto normales. Aorta torácica y vasos supraaórticos con calcificaciones parietales marginales. Tronco de arteria pulmonar mide 27 mm, de tamaño normal. Fusión calcificada entre el velo derecho y el no coronario. Pequeños linfonodos calcificados paratraqueales derechos. Esqueleto torácico sin alteraciones. Masa de partes blandas infiltrativa de la región cervical izquierda que se entiende levemente a la región superior del tórax e invade la vena yugular interna izquierda y se asocia a circulación colateral. Masa abdominal heterogénea de 5,8 x 4,4 cm heterogénea con uso de contraste EV que contacta con el lóbulo hepático izquierdo.

Impresión:
Masa cervical izquierda con invasión de la vena yugular. Masa abdominal de aspecto neoplásico. Ateromatosis aórtica y vasos supraaórticos.